Tomografía computada de tórax
Hallazgos: Vía aérea central permeable. Pequeños tapones mucosos en bronquiolos subsegmentarios para los segmentos apical y anterior del lóbulo superior derecho, asociada pequeños opacidades nodulares centrolobulillares en vidrio periféricas en el segmento apical del mismo lóbulo. No se observa focos de condensación. Nódulo sólido de 4 mm ubicado en el segmento posterior del lóbulo superior derecho (imagen 151). No se observa derrame pleural ni pericárdico. Corazón de tamaño normal. Calcificaciones en las arterias coronarias. Grandes vasos mediastínicos de calibre normal. Aorta levemente elongada. Placas de ateroma parcialmente calcificadas en el tronco braquiocefálico y arco aórtico. No se observa adenopatías mediastínicas, hiliares ni axilares. Algunos linfonodos calcificados mediastínicos e hiliares derechos. Hiperplasia del tejido glandular mamario bilateral. Tiroides de tamaño normal, pequeña lesión nodular hipodensa de 4 mm en el lóbulo tiroideo derecho. Pequeña hernia hiatal por deslizamiento. Cambios degenerativos multisegmentarios de la columna dorsal y en articulaciones esternocostales y acromioclavicular derecha. No se observa lesiones óseas infiltrativas.
Impresión: Hallazgos compatibles con bronquiolitis infecciosa del lóbulo superior derecho. Pequeño nódulo pulmonar derecho, inespecífico. Ateromatosis aortocoronaria. Pequeño nódulo tiroideo derecho.